TC de tórax

Hallazgos:
Tráquea y bronquios principales permeables. Estructuras vasculares mediastínicas de trayecto y calibre normales. No se observa linfonodos mediastínicos aumentados de tamaño. No se observan nódulos pulmonares sospechosos. Los signos de enfermedad pulmonar difusa fibrosante no presentan cambios significativos. Corazón de tamaño normal. Pericardio fino. No se observa derrame pleural.

Impresión:
Sin evidencia de diseminación secundaria. Enfermedad pulmonar difusa fibrosante estable.